DESCRIPCIÓN DE HALLAZGOS: Árbol traqueo-bronquial principal permeable. No se identifica imágenes de condensación ni nódulos sospechosos. Superficies pleurales y pericardio sin alteraciones. Corazón de tamaño normal. Grandes vasos mediastínicos de trayecto y calibre normales. Placa ateromatosa calcificada en el arco aórtico. No se observa linfonodos mediastínicos aumentados de tamaño. Esqueleto torácico sin lesiones traumáticas ni infiltrativas evidentes.
IMPRESIÓN: Examen sin evidencia de metástasis de primario conocido. Resto sin cambios.